TOMOGRAFÍA COMPUTADA DE TÓRAX

DESCRIPCIÓN DE HALLAZGOS:
Árbol traqueobronquial principal permeable. Pulmones adecuadamente insuflados. No se observan focos de condensación ni derrame pleural. Pequeño nódulo pulmonar de 3 mm en segmento lateral del lobulo medio. No se observa linfonodos mediastínicos aumentados de tamaño. Corazón de tamaño normal. Grandes vasos mediastínicos de calibre y trayecto normales. Imagen lineal de 12 x 5 mm, de densidad metálica en el lobulo tiroideo izquierdo (1400 UH).

IMPRESIÓN DIAGNÓSTICA:
Pequeño nodulo pulmonar de naturaleza indeterminada. Resto del examen sin hallazgos de significado patológico.